TC de tórax

Descripción de hallazgos:
Tráquea y bronquios principales permeables. Tenue aumento atenuación en vidrio esmerilado parcheado, de predominio basal y leve retículo. No se observan bronquiectasias por tracción, panalización o signos de atrapamiento aéreo. No se observa focos de condensación pulmonar. Nódulos pulmonares bilaterales: El mayor de 5 mm en segmento basal lateral del LII (Imagen 213), otro de 3mm en segmento basal anterior del LII (imagen 204), otro de 3mm en segmento lateral del LM (Imagen 169) y otro de 3mm en segmento posterior del LSD (Imagen 141). Nódulo de 5 mm en el lóbulo inferior derecho (imagen 199). Superficie pleural y pericárdica sin alteraciones. Grandes vasos mediastínicos de grosor y calibre normal. Placas de ateromatosis calcificadas en aorta y coronarias. Corazón de tamaño normal. No se observan linfonodos aumentados de tamaño Fractura por aplastamiento en cuerpo vertebral T12. Cambios degenerativos en columna dorsal.

Impresión diagnóstica:
Tenue vidrio esmerilado y retículo basal que puede corresponder a una enfermedad intersticial inicial. Nódulos pulmonares bilaterales, inespecíficos., Fractura por aplastamiento en cuerpo vertebral T12.